TC de tórax
Descripción de hallazgos: Traquea y bronquios principales permeables. Condensación en regiones posteriores de ambos lóbulos inferiores asociado a bandas atelectásicas. No se observa derrame pleural. No se visualizan signos de enfermedad intersticial. Pequeño nódulo de 5 mm. en el lóbulo superior derecho, no calcificado. Grandes vasos de calibre y configuración normal. Corazón de tamaño normal. No se observan linfonodos hiliares o mediastínicos aumentados de tamaño. Vía venosa con extremo en vena cava.
Impresión: Condensación pulmonar basal bilateral asociado a bandas atelectásicas. Pequeño nódulo pulmonar derecho inespecífico.